Informe de TC de tórax

Descripción de hallazgos:
Tráquea y bronquios principales permeables. No observo focos de contusión pulmonar. No hay derrame pleural ni pericárdico, tampoco neumotórax o neumomediastino. Pequeño nódulo pulmonar adosado a la cisura mayor a derecha, con aspecto de un linfonodo. Corazón y vasos del mediastino de calibre y trayecto normal en esta adquisición no contrastada no muestran evidencias de lesión traumática. Vía venosa central con extremo distal en vena cava superior. Sonda enteral con extremo dirigido a abdomen. Estructura osea de aspecto normal.